Tomografía computada de tórax

Hallazgos:
Adecuado contraste a nivel de arteria pulmonar y ramas segmentarias, sin defectos de llene sugerentes de trombos. Arteria pulmonar de calibre normal, mide 20 mm. Cámaras cardiacas de tamaño normal, con relación VD/VI menor a 1. Grandes vasos mediastínicos de calibre normal. Como variante anatómica, la arteria vertebral izquierda se origina del arco aórtico. Aorta de calibre normal en todos sus segmentos, sin imágenes parietales espontáneamente hiperdensas ni flap de disección. Mide en el plano valvular 24 mm, a nivel de senos de Valsalva 28 mm, 23 mm en la unión sinotubular, en aorta ascendente 25 mm, en arco proximal 23 mm, 24 mm en arco distal, en istmo 22 mm y 21 mm en aorta descendente. Árbol tráqueo-bronquial principal permeable. Pulmones bien insuflados, sin imágenes de condensación. No se observa derrame pleural. No se observa linfonodos mediastínicos aumentados de tamaño. Nódulos tiroideos bilaterales, el mayor de 18 mm a derecha.

Impresión diagnóstica:
Bocio multinodular. Resto del examen dentro de límites normales.